Tomografía computada de tórax

Hallazgos:
Árbol traqueo-bronquial principal permeable. Disminución del derrame pleural descrito en estudio previo, persistiendo leve derrame izquierdo, con realce de la superficie pleural. Han aparecido numerosas opacidades centrolobulillares, algunas con disposición en árbol en brote y otras nodulares, de predominio en lóbulos superiores y medio, las más periféricas contactan con la superficie pleural y plano cisural. Banda atelectásica del lóbulo inferior izquierdo. Corazón de tamaño normal. No se observa derrame pericardico. Ateromatosis coronaria. Grandes vasos mediastínicos de trayecto y calibre normales. Ateromatosis aortica. No se observan linfonodos mediastínicos aumentados de tamaño. Esqueleto torácico sin lesiones traumáticas ni infiltrativas evidentes.

Impresión:
Opacidades nodulares de distribución pericisural y otros centrolobulillares con disposición en árbol en brote. Si bien estas pueden corresponder a Sarcoidosis, el antecedente de sepsis hace plantear la posibilidad de cuadro infeccioso sobreagregado. Leve derrame pleural derecho, con aparente realce de la superficie pleural que puede estar en contexto infeccioso. Ateromatosis aortocoronaria.